Informe de TC de tórax

Descripción de hallazgos:
Árbol tráqueo-bronquial principal permeable. Grandes vasos mediastínicos de trayecto y calibre normal. Pulmones bien insuflados, con múltiples pequeños nódulos centrolobulillares aislados en ambos campos pulmonares, con agrupación de ellos formando una masa cavitada de 5,7cm en el lóbulo inferior derecho, asociado a imágenes de árbol en brote. No se observa derrame pleural. Adenopatias mediastínicos pretraqueales e hiliares. Corazón de tamaño normal.

Impresión:
Lesión pulmonar cavitada, que hace plantear como primera posibilidad una TBC.